Tomografía computada de tórax

Hallazgos:
Examen técnicamente adecuado, con buena opacificación de la arteria pulmonar y sus ramas. No se observan defectos de llene endovasculares en el árbol arterial pulmonar compatibles con trombos. Tronco de la arteria pulmonar de 26 mm de diámetro. Relación VD/VI < 1. Ambos valores en rango normal. Restantes vasos mediastínicos sin alteraciones. Corazón de tamaño normal. No se observa derrame pericárdico. No se observan linfonodos mediastínicos aumentados de tamaño. Árbol traqueo-bronquial principal permeable. Parénquima pulmonar sin imágenes de condensación ni nódulos mayores de 4 mm. No se observa derrame pleural. Barra de fijación lateral izquierda, con tornillos transcorporales en los cuerpos vertebrales de T5 y T8, con canastillo vertebral a este nivel.

Impresión:
Examen negativo para tromboembolismo pulmonar. Cambios postquirúrgicos con osteosíntesis de la columna dorsal.